Tomografía computada de tórax
Hallazgos: Examen limitado por artefacto de movimiento. Aorta torácica de calibre normal sin alteraciones parietales en el arco y segmento descendente, aorta ascendente no valorable por movimiento. Arteria pulmonar de calibre normal, permeable, sin evidencia de tromboembolismo central. Derrame pleural leve bilateral, que ha disminuido respecto a estudio previo. Vía aérea central permeable, pulmones poco insuflados con atelectasia parcial de ambos lóbulos inferiores, la cual ha disminuido respecto estudio previo. Vía venosa subclavia derecha, con extremo distal en aurícula derecha. Corazón de tamaño conservado. No observo derrame pericárdico. Elevación del hemidiafragma derecho.
Impresión: Disminución de derrame pleural y las atelectasias pulmonares con respecto a estudio precedente. Estudio con limitaciones técnicas, que no demuestra tromboembolismo pulmonar ni síndrome aórtico agudo.